TOMOGRAFÍA COMPUTADA DE TÓRAX

DESCRIPCIÓN DE HALLAZGOS:
Árbol traqueobronqueal principal permeable. No se identifican focos de condensación. Los nódulos menores a 2 mm descritos, no presentan cambios (Imágenes 183, 244, 274 y 287). Algunos nódulos calcificados de aspecto benigno. No han aparecido nuevos nódulos. No se identifica derrame pleural ni pericárdico. Hernias de Bochdalek bilaterales. Corazón de tamaño normal. Grandes vasos mediastínicos sin alteraciones. No se identifican adenopatías mediastínicos ni hiliares. No se aprecian lesiones traumáticas ni destructivas en el esqueleto torácico. Catéter con reservorio pectoral derecho con extremo distal en vena cava superior.

IMPRESIÓN DIAGNÓSTICA:
Nódulos pulmonares de naturaleza indeterminada, estables.